INFORME DE TC DE TÓRAX

DESCRIPCIÓN DE HALLAZGOS:
Árbol traqueo-bronquial principal permeable. Enfermedad pulmonar caracterizada por reticulo intralobulillar y vidrio esmerilado de distribución central y periférica, asociada a patrón de atenuación en mosaico y signos de fibrosis (bronquiolectasias por tracción). El componente de fibrosis ha aumentado discretamente con respecto a examen previo de enero 2015. No se observa panalización. No se observa imágenes de condensación ni nódulos sospechosos. Superficies pleurales y pericardio sin alteraciones. Leve cantidad de líquido pericardico. Corazón de tamaño normal. Aorta y vasos supra-aórticos de calibre normal, con placas de ateroma parcialmente calcificadas. El tronco de la arteria pulmonar levemente aumentado de calibre, mide 31 mm. Linfonodos prominentes a nivel subaórtico, paratraqueales inferiores derechos e infracarinales de hasta 12 mm de diámetro menor. Linfonodos hiliares bilaterales de hasta 10 mm a derecha. Esqueleto torácico sin lesiones traumáticas ni infiltrativas evidentes. Hernia hiatal por deslizamiento.

IMPRESIÓN DIAGNÓSTICA:
Enfermedad pulmonar difusa fibrosante, con discreta progresión del componente de fibrosis.